Hallazgos:
Traquea y bronquios principales permeables. Pequeño traqueocele superior. Dilatación aislada de bronquios en el segmento anterior del lóbulo inferior derecho asociado a una opacidad lineal de aspecto cicatricial. Condensación en los segmentos posterior y lateral del lóbulo inferior izquierdo, subpleural. En el segmento superior de este mismo lóbulo se visualiza una condensación de morfología nodular de 12 mm., no cavitada. Una condensación de similares características se visualiza en el segmento superior del lóbulo inferior derecho de 18 mm. Asociado a la alteraciones descritas se visualizan algunos nódulos centro lobulillares escasos en el lóbulo inferior derecho y opacidades en vidrio esmerilado y distribución peribronquial en el lóbulo superior derecho. En el lóbulo superior derecho se aprecia una banda lineal gruesa de aspecto residual. Imágenes de enfisema centro lobulillar y parasepatal con bulas de hasta 1,5 cm. de diámetro. Grandes vasos de configuración y calibre conservado. Ateromatosis aórtica y de arterias coronarias. Corazón de tamaño normal. No se observan linfonodos hiliares o mediastínicos aumentados de tamaño. En el espesor del bazo se observa una lesión hipodensa con refuerzo periférico en anillo que mide 10 mm. de diámetro.

Impresión:
Las opacidades de condensación descritas en el parénquima pulmonar son compatibles con neumonía. Existen dos focos de relleno alveolar nodular, lo cual no es categórico, pero puede ser manifestación de una aspergilosis invasiva. Enfisema pulmonar. Bonquiectasia aislada en el lóbulo inferior derecho. Lesión focal esplénica que dada su característica puede corresponder a un pequeño absceso.